DESCRIPCIÓN DE HALLAZGOS:
Moderada opacificación de la arteria pulmonar y sus ramas, en esta condiciones no se observan defectos de llene endovasculares en el árbol arterial pulmonar compatibles con trombos. Tronco de la arteria pulmonar de 22 mm de diámetro. Relación VD/VI < 1. Ambos valores en rango normal. Origen común del tronco braquiocefálico derecho y la arteria carótida izquierda, que constituye una variante de la normalidad. Corazón de tamaño normal. Hipertrofia concéntrica del ventrículo izquierdo. No se observa derrame pericárdico. No se observan linfonodos mediastínicos aumentados de tamaño. Árbol traqueo-bronquial principal permeable. Parénquima pulmonar sin imágenes de condensación ni nódulos sospechosos. Bandas atelectásicas retractiles basales derechas. No se observa derrame pleural. Esqueleto torácico sin lesiones óseas destructivas.

IMPRESIÓN:
Examen negativo para tromboembolismo pulmonar. Hipertrofia concéntrica del VI. Atelectasia parcial del LID.